Tomografía computada de tórax

Hallazgos:
Vía aérea principal permeable, con algunas secreciones en el lumen de la tráquea y bronquios lobares. Engrosamiento bilateral de las paredes bronquiales. No se observan focos de condensación ni nódulos pulmonares sospechosos. Nódulo calcificado de 7 mm en el segmento posterior del lóbulo superior derecho, benigno. No se observa derrame pleural. Grandes vasos mediastínicos de calibre y trayecto conservados. Corazón de tamaño normal. Linfonodos mediastínicos de tamaño normal.

Impresión:
Examen sin hallazgos de significado patológico.